INFORME DE TC DE TÓRAX

DESCRIPCIÓN DE HALLAZGOS:
Árbol traqueobronquial principal permeable. No se observan focos de condensación ni nódulos pulmonares. Bandas atelectásicas subsegmentarias basales a izquierda. Superficies pleurales y pericardio sin alteraciones. Corazón de tamaño normal. Grandes vasos mediastínicos permeables y de calibre normal. No se observan linfonodos mayores a 10 mm. Hernia diafragmática posterior izquierda, sin signos de complicación. No se observan lesiones óseas de carácter agresivo. Glándula tiroides aumentada de tamaño con algunos pequeños nódulos. Reservorio de quimioterapia pectoral derecho con extremo distal del catéter en vena cava superior.

IMPRESIÓN:
Estudio sin evidencia de diseminación torácica. Bocio nodular, se sugiere estudio con ultrasonido.